HALLAZGOS:
Examen con adecuada opacificación de la arteria pulmonar y sus ramas. Artefacto de movimiento respiratorio. En estas condiciones ya no se observan trombos en el tronco ni en las arterias pulmonares principales. Sin embargo, se mantiene de similar extensión la dilatación y trombosis en todas las arterias lobares hacia distal. Tronco de la arteria pulmonar de 28 mm de diámetro (antes 32 mm). Restantes grandes vasos mediastínicos de calibre normal. Corazón de tamaño normal. No se identifica derrame pericárdico ni trombos intracavitarios. Se ha resuelto el derrame pleural derecho. No se identifican adenopatías. Vía aérea principal permeable. Aumento de tamaño de los nódulos pulmonares bilaterales sólidos y aparición de nuevos nódulos, que comprometen todos los lóbulos, de distribución aleatoria, el de mayor tamaño en contacto con la cisura mayor, en el segmento superior del LII, mide 18 mm (imagen 140, serie 2). Bandas atelectásicas basales bilaterales. No se observa condensaciones No se observan lesiones óseas de aspecto agresivo. Catéter yugular derecho con extremo distal en vena cava superior. Sonda enteral avanzada a abdomen.

IMPRESIÓN:
Tromboembolismo pulmonar bilateral reciente, de menor extensión, sin signos de sobrecarga ventricular derecha. Nódulos pulmonares bilaterales, de mayor tamaño y número, compatibles con metástasis.